TOMOGRAFÍA COMPUTADA DE TÓRAX

HALLAZGOS:
Árbol traqueo bronquial principal permeable. Engrosamiento de las paredes bronquiales y algunas secreciones en la vía aérea periférica. No se identifican imágenes de condensación. Dos pequeños nódulos pulmonares en los segmentos basal lateral del lóbulo inferior izquierdo y basal posterior del lóbulo inferior derecho de 3 mm (IMG 93 y 104). Atelectasia parcial lingular inferior. No se observa derrame pleural. Pericardio sin alteraciones. Corazón de tamaño normal. Grandes vasos mediastínicos de calibre y trayecto conservados. No se observan linfonodos mediastínicos aumentados de tamaño. Pequeños linfonodos cervical inferior izquierdo y prevascular calcificado. Pequeña imagen esclerótica a nivel del tercio lateral del ala escapular derecha de 5 mm, sin cambios respecto al estudio previo, impresiona corresponder a foco de enostosis. No se identifican lesiones óseas traumáticas ni de aspecto agresivo. Vesícula biliar con cálculos calcificados en su interior.

IMPRESIÓN DIAGNÓSTICA:
Pequeños nódulos pulmonares de naturaleza indeterminada. Colelitiasis.